Informe de TC de tórax
Hallazgos: Vía aérea central permeable. Pulmones adecuadamente insuflados, sin imagen de condensación. No observo nódulos pulmonares ni signos de enfermedad pulmonar intersticial. Superficies pleurales, pericardio sin alteraciones. El corazón y las estructuras vasculares del mediastino no muestran alteraciones. No observo lesiones óseas.
Impresión diagnóstica: Sin evidencia de diseminación torácica.